TOMOGRAFÍA COMPUTADA DE TÓRAX
HALLAZGOS: Vía aérea principal permeable. No se observa focos de condensación ni nódulos pulmonares mayores de 5 mm. Pequeños nódulos calcificados pulmonares bilaterales, benignos. Leve enfisema pulmonar centrolobulillar. Retículo subpleural de predominio basal, acompañado de engrosamiento septal interlobulillar, bronquiolectasias por tracción y vidrio esmerilado, sin panalización, con extensión estable respecto a examen previo No se observa derrame pleural. Grandes vasos mediastínicos permeables y de calibre conservado. Placas de ateroma parcialmente calcificadas aórticas y en el origen de los troncos supraaórticos, algunas de superficie ulcerada en la aorta descendente. Corazón de tamaño conservado. No se observa derrame pericárdico. Extensas calcificaciones en arterias coronarias. Linfonodos cervicales inferiores, mediastínicos prevasculares, paratraqueales superiores e inferiores derechos, subaórticos, subcarinales e hiliares bilaterales aumentados de tamaño hasta 13 mm. Esqueleto torácico sin lesiones infiltrativas.
IMPRESIÓN: Adenopatías mediastínicas, hiliares y cervicales inferiores bilaterales. Enfermedad pulmonar difusa con fibrosis, con patrón de posible UIP. Ateromatosis aortocoronaria. Leve enfisema pulmonar.